Informe de TC de tórax

Descripción de hallazgos:
Vía aérea central permeable. Parénquima pulmonar de volumen y arquitectura conservados. Masa sólida vascularizada bien delimitada de la región central del segmento lateral del lóbulo medio, que mide 43 mm, que determina desplazamiento de los bronquios adyacentes. Atelectasia subsegmentarias bilaterales. Corazón y vasos mediastínicos de calibre y trayecto normal, no hay adenopatías mediastínicas. Adenopatía de 30 mm en axila izquierda. No hay alteración de la pleura, ni el pericardio. Imagen de abdomen superior muestra una imagen sospechosa de masa del páncreas de unos 4 cm en la unión del cuerpo con la cola. No hay lesiones óseas destructivas.

Impresión diagnóstica:
Masa pulmonar derecha. Adenopatía axilar izquierda. Posible masa pancreática, se sugiere estudio dirigido con RM.